Tomografía computada de tórax
Hallazgos: Adquisición en espiración y con artefacto de movimiento respiratorio, lo que limita la interpretación del examen. En estas condiciones se observa: Árbol traqueo-bronquial principal permeable. Engrosamientos pleuroparenquimatosas apicales bilaterales, con algunas calcificaciones, de aspecto cicatricial. Bandas atelectásicas en ambas bases pulmonares. Enfisema paraseptal leve. Superficies pleurales y pericardio sin alteraciones. Corazón aumentado de tamaño, a expensas del VI. Grandes vasos mediastínicos de trayecto y calibre normales. No se observan linfonodos mediastínicos aumentados de tamaño. Linfonodo peri epicárdico de 5 mm. Linfonodos hiliares y paratraqueales derechos calcificados. Esqueleto torácico sin lesiones de aspecto agresivo. Espondilosis dorsal y cervical. Nódulo tiroideo derecho de 16 mm. Se observan al menos tres lesiones hipodensas redondeadas en ambos lóbulos hepáticos, la mayor de ellas de 20 mm, con densidad media de 10 UH.
Impresión: Cardiomegalia. Enfisema pulmonar leve. Nódulo tiroideo. Lesiones hepáticas, de aspecto quístico.